Hallazgos: Vía aérea central permeable. Focos parcheados de vidrio esmerilado en ambos lóbulos superiores, mayor a derecha. Atelectasia del lóbulo medio y de los segmentos basales derechos. Severo derrame pleural derecho, con densidad líquida, no identificando signos categóricos de loculación ni engrosamientos nodulares de la pleura. Realce liso de las hojas pleurales. No se observa derrame pleural izquierdo. Corazón de tamaño normal. No se observa derrame pericárdico. Calcificaciones coronarias. Tronco de la arteria pulmonar mide 29 mm, sin cambios. El resto de los grandes vasos mediastínicos de trayecto y calibre normales. Placas de ateroma cálcicas en arco aórtico, aorta descendente y troncos supraaórticos. Algunos linfonodos mediastínicos menores de 10 mm. Varices periesofágicas. Fracturas por acuñamiento de cuerpos vertebrales T9, T11 y L1, sin cambios. No identifico lesiones óseas infiltrativas.
Impresión: Severo derrame pleural derecho sin signos de loculación. Pequeños focos parchados de vidrio esmerilado en lóbulos superiores de aspecto inflamatorio infeccioso. Resto sin cambios.